TC de tórax

Hallazgos:
Signos de enfermedad intersticial fibrosa sin cambios significativos. No se observa aparición de nódulos pulmonares sospechosos. Atelectasia cicatricial del lóbulo medio. Corazón y grandes vasos sin cambios. Linfonodos mediastínicos e hiliares estables en morfología y tamaño. Vía venosa en vena cava superior.

Impresión:
Examen sin cambios significativos al comparar con estudio anterior.